Hallazgos: Se cuenta con examen previo realizado el 7 de septiembre del 2012 para comparar. Arbol tráqueo bronquial principal permeable. Pequeño traqueocele derecho en el tercio superior de la tráquea. Corazón de tamaño normal. No se observa derrame pericárdico. Adenopatías paratraqueales, prevasculares y subcarinales de hasta 11 mm de diámetro menor, algunas con centro hipodenso. Aorta y troncos supraaórticos principales permeables, de calibre normal. En el parénquima pulmonar persiste condensación que compromete el segmento superior del lóbulo inferior derecho, segmentos basales, región hiliar y parte del lóbulo medio, de mayor tamaño que en examen previo disponible. Engrosamiento del intersticio axial, con áreas de vidrio esmerilado y micro-nódulos de distribución peri-linfática que comprometen el segmento anterior del lóbulo superior derecho y segmento superior y basal lateral del lóbulo inferior ipsilateral, de mayor cuantía respecto a examen previo disponible. No se identifica derrame pleural ni neumotórax.
Impresión: Persistencia y aumento de la condensación pulmonar a derecha asociado a compromiso del intersticio axial, periférico y adenopatías mediastínicas. La evolución y sus características tomográficas en este control son compatibles con una enfermedad neoplásica.